DESCRIPCIÓN DE HALLAZGOS: Se obtuvo una representación adecuada de las venas yugulares internas proximales, yugulares externas, subclavias y vena cava superior. Existe asimetría de las venas yugulares internas de modo que la derecha presenta un mayor calibre. En cuanto a las venas yugulares externas están también son levemente asimétricas siendo la izquierda de mayor calibre. Ambas venas yugulares internas, y venas subclavias se encuentran permeables, sin defectos endoluminales ni áreas de estenosis. Los troncos venosos innominados y la vena cava superior también se necuentran permeables, sin evidencia de compresión extrínseca o defectos de llene. Aurícula derecha amplia. Seno coronario y vena cava inferior permeables. Aorta torácica y arteria pulmonar de calibre normal. No hay adenopatías mediastínicas hiliares ni supraclaviculares. La imagen del abdomen superior muestran varias imágenes hipodensas, en el hígado, compatible con pequeños quistes.
IMPRESIÓN: Sin evidencias de estenosis, ni trombosis de venas subclavias, innominadas ni vena cava superior. Imágenes sugerentes de quistes hepáticos.